TC de tórax
Hallazgos: Tráquea y bronquios permeable, de calibre normal. Enfisema pulmonar centro lobulillar y paraseptal mayor en las regiones superiores de ambos campos pulmonares. Extensas opacidades de relleno alveolar, algunos de morfología nodular de distribución peribroncovascular y periférica, algo mayor en las regiones inferiores. No se observa derrame pleural. Grandes vasos mediastínicos de trayecto y calibre conservado. Corazón de tamaño normal. Pericardio sin alteraciones. Adenopatías mediastínicas paratraqueales, en la ventana aorto-pulmonar e hiliares bilaterales. Estructura ósea de aspecto conservado.
Impresión: Compatible con enfermedad metastásica pulmonar. Un compromiso infeccioso o secundario a tratamiento parece menos probable. Enfisema pulmonar. Adenopatías mediastínicas.